TOMOGRAFÍA COMPUTADA DE TÓRAX
HALLAZGOS: Árbol traqueobronquial principal permeable. Enfisema centrolobulillar leve de predominio apical. Parénquima pulmonar sin imágenes de condensación ni nódulos sospechosos. Algunas bandas atelectásicas basales. No se aprecia derrame pleural. Corazón de tamaño normal. Pericardio sin alteraciones. Grandes vasos mediastínicos de trayecto y calibre normales. No se aprecia lesiones óseas traumáticas ni destructivas. Hernia hiatal y dudoso engrosamiento de las paredes esofágicas distales. Linfonodo paraesofágico prominente. No se observa linfonodos mediastínicos aumentados de tamaño.
IMPRESIÓN DIAGNÓSTICA: Hernia hiatal y linfonodo prominente adyacente. Según grado de sospecha clínica, evaluar estudio con endoscopía. Enfisema centrolobulillar leve.